TC de tórax
Antecedentes: No disponibles en orden de examen. Se compara con TC de tórax del 17-10-2019.
Hallazgos: Árbol traqueo-bronquial principal permeable. Prácticamente se han resuelto las imágenes de condensación observadas en estudio previo. En particular la condensación de mayor tamaño del lóbulo medio ya no se visualiza, persistiendo tenue vidrio esmerilado donde antes se ubicaba la condensación. Persiste el leve engrosamiento liso del plano cisural. Los pequeños focos nodulares del lóbulo superior e inferior izquierdos, actualmente son de significativo menor tamaño y marginados por vidrio esmerilado. No han aparecido nuevos focos de condensación ni nódulos sospechosos. Enfisema centroacinar aislado y paraseptal de predominio en lóbulos superiores. Resolución del derrame pleural derecho. Corazón de tamaño normal. Pericardio sin alteraciones. Grandes vasos mediastínicos de calibre conservados. Fina placa cálcica en arco aórtico. No se observan adenopatías mediastínicas. Esqueleto torácico sin lesiones óseas destructivas. Cálculos calcificados en la vesícula.
Impresión: Prácticamente se ha resuelto los focos de condensación en comparación a examen previo. Resolución del derrame pleural derecho. Mínima ateromatosis aórtica. Colecistolitiasis.